Tomografía computada de tórax

Hallazgos:
Tráquea y bronquios principales permeables. En el parénquima pulmonar no se observan nódulos, focos de condensación ni signos de enfermedad intersticial. En el mediastino los vasos pulmonares presentan configuración y calibre normal. Dilatación de aorta ascendente con una diámetro máximo de 4.6 cm. Ateromatosis. Corazón de tamaño normal. No se observan linfonodos mediastínicos aumentados de tamaño.

Impresión diagnóstica:
Examen sin hallazgos sugerentes de diseminación secundaria intratorácica. Ateromatosis aórtica. Dilatación de aorta descendente.